Hallazgos:
Aorta torácica y porción alta de la aorta abdomianl de calibre y trayecto conservados en todos sus segmentos. Troncos arteriales supraaórticos permeables, de trayecto y calibre normales. Tronco celiaco, arteria mesentérica superior, mesentérica inferior y renales permeables, de calibre conservado, sin áreas de estenosis. No se observan defectos de llene endovasculares en el árbol arterial pulmonar compatibles con trombos. Tronco de la arteria pulmonar de 23 mm de diámetro. Relación VD/VI < 1. Ambos valores en rango normal. Linfonodos mediastínicos de tamaño normal. Corazón de tamaño normal. Superficies pleurales y pericardio sin alteraciones. Árbol traqueo-bronquial principal permeable. Pulmones adecuadamente insuflados, sin imágenes de condensación ni nódulos. Esqueleto torácico sin lesiones.

Impresión diagnóstica:
Examen sin hallazgos patológicos.